Tomografía computada de tórax
Descripción de hallazgos: Árbol traqueo-bronquial principal permeable. Engrosamiento bronquial difuso, mayor en lóbulo inferior izquierdo, donde se identifican impactaciones mucosas en bronquios subsegmentarios, asociado a imagen de condensación basal posterior izquierda. También se identifican pequeños focos de opacidad en vidrio esmerilado asociados a engrosamiento y leve dilatación bronquial en el lóbulo superior derecho. Incipientes opacidades reticulares subpleurales ambos lóbulos inferiores. Atelectasia parcial del lóbulo superior derecho y bandas atelectásicas subsegmentarias bibasales. Leve enfisema pulmonar centrolobulillar no confluente y paraseptal, de predominio en lóbulos superiores. No se observa derrame pleural ni pericárdico. Grandes vasos mediastínicos de calibre conservado. Placas ateromatosas calcificadas en aorta y vasos supraaórticos. Como variante anatómica la arteria carótida común izquierda se origina del tronco arterial braquiocefálico. Vasos carotídeos comunes elongados. Corazón de tamaño normal. Calcificaciones en vasos coronarios. No se identifican linfonodos mediastínicos aumentado de tamaño. Esqueleto torácico sin lesiones de aspecto infiltrativo ni destructivo evidentes. Pequeña hernia hiatal por deslizamiento.
Impresión: Condensación basal posterior izquierda y pequeños focos de vidrio esmerilado en lóbulo superior derecho, de posible origen infeccioso inflamatorio. Leve enfisema pulmonar. Ateromatosis aortocoronaria y de vasos supraaórticos. Pequeña hernia hiatal.